Informe de TC de tórax
Hallazgos: Vía aérea principal permeable, con engrosamiento de su pared. No se observa focos de condensación ni nódulos pulmonares sospechosos. Leve a moderado enfisema pulmonar centrolobulillar. No se observa derrame pleural. Superficie pleural lisa. Grandes vasos mediastínicos permeables y de calibre conservado, con extensas placas de ateroma parcialmente calcificadas en la aorta y los troncos supraaórticos, las placas del arco aórtico y aorta descendente presentan superficie irregular. Corazón de tamaño normal. Calcificaciones en arterias coronarias. No se observa derrame pericárdico. No se identifica adenopatías mediastínicas. Leve aumento de tamaño de la glándula tiroides. Esqueleto torácico sin lesiones infiltrativas. Secuelas de fracturas costales derechas. Primer arco costal izquierdo hipoplásico.
Impresión diagnóstica: Enfisema pulmonar. Ateromatosis aortocoronaria, con placas de aspecto vulnerable en aorta descendente y arco aórtico.